HALLAZGOS:
Pulmones hipoinsuflados. Dilatación del tronco de la arteria pulmonar (35mm). Corazón aumentado de tamaño. Pulmones con opacidad bilateral difusa en vidrio esmerilado, hallazgo de dudoso valor por la hipoinsuflacion. En ambas bases, se observa engrosamiento del intersticio con patrón reticular con bronquiolectasias por traccion, sin panal. Atelectasia segmentaria basal izquierda. No se observa derrame pleural. No se observa linfonodos mediastínicos aumentados de tamaño. Sonda enteral desde esófago a estómago. Calcificaciones de la pared aórtica.

IMPRESIÓN DIAGNÓSTICA:
Patrón pulmonar inespecífico que podría estar en el contexto de una enfermedad pulmonar difusa con elementos de fibrosis ¿NSIP fibrosa?